TC de tórax

Hallazgos:
La aorta ascendente se observa dilatada, mide 4,7 cm. de diámetro. Placas de ateroma en el cayado aórtico y la aorta descendente. En el cayado aórtico se observa un aneurisma sacular de 4,9 cm. de diámetro, parcialmente trombosado, con calcificaciones parietales periféricas, sin signos de complicación actual. No se observan hematomas intramurales ni flap de disección aórtica. Corazón aumentado de tamaño. No observo linfonodos hiliares ni mediastínicos aumentados de tamaño. No se observan nódulos pulmonares. Escasas imágenes parenquimatosas de aspecto reticular en ambas bases pullmonares, inespecíficas. Hernias de Bochdalek bilateral con contenido adiposo.

Impresión:
Dilatación de aorta ascendente. Ateromatosis aórtica. Aneurisma sacular del cayado aórtico parcialmente trombosado. Ateromatosis de arterias coronarias. Corazón aumentado de tamaño.